Descripción de hallazgos:
Árbol traqueo-bronquial principales permeables. Leve enfisema bilateral de distribución centrolobulillar. Atelectasias subsegmentaria en el segmento posterobasal del lóbulo inferior izquierdo Nódulos pulmonares descritos previamente, sin cambios de tamaño. No han aparecido nuevos nódulos. Tercer En el lóbulo superior derecho se observan de tensión focos de condensación que compromete el segmento medial es asociada a otros foco de condensación de distribución peribroncovascular, y opacidades en vidrio esmerilado centrolobulillar, en el lóbulo inferior y en el lóbulo medio. La condensación mayor se extiende hacia el segmento superior y presenta una cavitación pequeña en su espesor, de 13 mm. Leve derrame pleural derecho, sin signos de tabicación. Corazón de tamaño normal. Superficies del pericardio sin alteraciones Grandes vasos mediastínicos de trayecto y calibre normales. Ateromatosis cálcica aortica y coronaria. Calcificaciones válvula mitral y aortica. Linfonodos mediastínicos paratraqueal inferior izquierda y periesofagicos sin cambios significativos. En la región hiliar derecha se observa imagen de partes blandas que rodean estructura bronquial y que puede corresponder a adenopatías con un compromiso infiltrativo a este nivel, mayor que el estudio anterior. su límite se confunden con la condensación previamente descrita. Engrosamiento parietal esofágico. Endoprótesis sin cambios de posición. En el extremo proximal de la prótesis esofágica se identifica un engrosamiento concéntrico esofágico descrito previamente, que disminuye el lumen. No se observa lesiones traumáticas ni infiltrativas en el esqueleto torácico Glándula tiroides difusamente aumentada de tamaño.

Impresión diagnóstica:
Extenso compromiso del espacio aéreo que impresiona inflamatorio-infeccioso, mayor en el lóbulo inferior derecho. Leve derrame pleural derecho. Imagen de partes blandas que rodea a la estructura hiliares derechas que corresponde a adenopatías o un compromiso infiltrativo. Resto del estudio sin cambios. Se sugiere controlar. INFORME PACIENTE PROTOCOLO SEGÚN RECIST V 1.1 LESIONES TARGET Nº Órgano Subsitio Medidas (mm) 1 Pulmón LSI (Img 61 ) 4 2 Pulmón LSI (Img 72) 11 3 Mediastino Periesofágico (Img 122 ) 10 4 Sumatoria Total 25 LESIONES NO TARGET Nº Órgano Subsitio 1 Pulmón bilateral Presente Ä LESIONES NUEVAS Nº Órgano Subsitio Medidas (mm) 1 2 3